Informe de TC de tórax
Descripción de hallazgos: Examen técnicamente adecuado, con buena opacificación de la arteria pulmonar y sus ramas. No se observan defectos de llene en el árbol arterial pulmonar compatibles con trombos. Tronco de la arteria pulmonar de 26 mm de diámetro. Cámaras cardiacas de tamaño conservado, con relación VD/VI < 1. No se observa derrame pericárdico. Grandes vasos mediastínicos sin alteraciones. Ateromatosis aórtica calcificada. No se observan linfonodos mediastínicos aumentados de tamaño. Derrame pleural laminar izquierdo con atelectasia pasiva. Árbol traqueo-bronquial principal permeable. Atelectasias subsegmentarias del medial del lóbulo medio y del basal anterior del lóbulo inferior izquierdo. Pequeño quiste pulmonar de 6 mm en el segmento apical del lóbulo inferior izquierdo. No se observa imágenes de condensación ni nódulos de aspecto sospechoso. Aplastamiento con acuñamiento anterior del cuerpo vertebral L1.
Impresión: Examen sin evidencias de tromboembolismo pulmonar. Derrame pleural laminar izquierdo con atelectasia pasiva. Ateromatosis aórtica calcificada. Aplastamiento con acuñamiento anterior del cuerpo vertebral L1.